INFORME DE TC DE TÓRAX

DESCRIPCIÓN DE HALLAZGOS:
Árbol traqueo-bronquial principal permeable. Pulmones bien insuflados. No se observan focos de condensación. Pequeños nódulos derechos, menores de 3 mm: segmento lateral de LM (imagen 191) y en segmento basal lateral de LID (imagen 187). nódulos subpleural apical derecho (imagen 72). Quiste enfisematoso de 15 mm en la língula. Superficies pleurales y mediastínicas sin alteraciones. Corazón de tamaño normal. Grandes vasos de trayecto y calibre normales. Calcificación parietal origen de arteria subclavia derecha. No se observan linfonodos mediastínicos aumentados de tamaño. Esqueleto torácico sin lesiones óseas traumáticas ni infiltrativas. Focos de enostosis en cuerpo de T12. Nódulo mamario izquierdo de 4 mm.

IMPRESIÓN:
Pequeños nódulos pulmonares inespecíficos.